Descripción de hallazgos: Árbol traqueo bronquial principal permeable. Ascenso diafragmático izquierdo. Bronquiectasias a nivel de los segmentos basal posterior del lóbulo inferior izquierdo y medial del lóbulo medio. Pequeños nódulos mal definidos de distribución centrolobulillar pulmonares derechos y en língula, mayores en el lóbulo medio. Atelectasia parcial y pequeño foco de relleno alveolar triangular periférico del lóbulo medio. Atelectasias subsegmentarias bibasales. Opacidad nodular subpleural de 7 mm en el segmento basal anterior del lóbulo inferior derecho (IMG 108) y de 4 mm en el segmento superior del lóbulo inferior derecho (IMG 70). Otras imágenes nodulares menores de 4 mm en lóbulos inferiores. No se observa derrame pleural. Corazón de tamaño normal. Leve cantidad de líquido pericárdico. Grandes vasos mediastínicos de calibre y trayecto normales. No se observan linfonodos mediastínicos aumentados de tamaño. Hernia hiatal por deslizamiento. Esqueleto torácico sin lesiones de aspecto agresivo.
Impresión diagnóstica: Bronquiectasias y signos inflamatorios bronquiales bilaterales, mayores en lóbulo medio. Pequeño foco de relleno alveolar en lóbulo medio. Pequeños nódulos pulmonares de naturaleza indeterminada. Hernia hiatal.